TC DE TÓRAX

HALLAZGOS:
Examen limitado por artefacto de movimiento respiratorio. Árbol tráqueo bronquial principal permeable. Engrosamiento de las paredes bronquiales. Focos de condensación bilaterales, con aéreas de atenuación en vidrio esmerilado en los segmento posterior del LSD, ápico-posterior del LSI, lateral del lóbulo medio, língula y principalmente en los segmentos basales posterior y lateral del LID y en los segmentos basales del LII. Engrosamiento septal liso de bilateral. Leve derrame pleural bilateral. Leve enfisema centrolobulillar y paraseptal. No se identifica nódulos sospechosos. Algunos nódulos mal definidos menores de 5 mm bilaterales. Derrame pleural bilateral leve. Pericardio sin alteraciones. Corazón de tamaño normal. Calcificaciones valvulares aórticas, en el anillo mitral y en arterias coronarias. El tronco de la arteria pulmonar mide hasta 33 mm. Aorta de calibre normal. Extensas calcificaciones parietales aorticas y de vasos supraaórticos. No se identifica linfonodos mediastínicos mayores de 10 mm. Secuelas de fracturas costales derechas. Imagen calcificada en el lóbulo hepático derecho de 12 mm.

IMPRESIÓN DIAGNÓSTICA:
Neumonía multifocal, con mayor compromiso en el lóbulo inferior izquierdo. Enfisema pulmonar. Leve derrame pleural bilateral. Algunos signos de edema intersticial. Dilatación de la arteria pulmonar. Extensa ateromatosis de aorta, vasos supraaórticos y arterias coronarias.